INFORME DE TC DE TÓRAX

HALLAZGOS:
Árbol traqueo-bronquial principal permeable. No se observa imágenes de condensación ni nódulos mayores de 4mm. En el segmento anterior del LSD se observan imagenes nodulares centrolobulillares con tenue opacidad en vidrio esmerilado asociado a opacidad lineal de aspecto atelectásico, inespecíficas. atelectasias subsegmentarias bibasales. Superficies pleurales y pericardio sin alteraciones. Corazón de tamaño normal. calcificaciones en arterias coronarias. Grandes vasos mediastínicos de trayecto y calibre normales. No se observan linfonodos mediastínicos aumentados de tamaño. Fractura no desplazada de rasgo transverso en el tercio medio superior del esternón. Esqueleto torácico sin otras lesiones traumáticas ni infiltrativas evidentes.

IMPRESIÓN:
Fractura no desplazada del tercio medio superior del esternón.